Informe de TC de tórax

Descripción de hallazgos:
Árbol tráqueo-bronquial principal permeable. Engrosamiento bronquial bilateral y algunos bronquios levemente dilatados. Hay zonas de menor atenuación en el parénquima de distribución en parches con disminución de la vascularización en estas mismas zonas. Opacidades nodulares en vidrio esmerilado periféricas peribroncovasculares en el lóbulo superior derecho y algunos nódulos centrolobulillares escasos. Disminución de volumen global del lóbulo inferior derecho. En comparación a TC tórax anterior ha disminuido zonas de vidrio esmerilado asociado a dilatación bronquial en el lóbulo inferior derecho con regresión del patrón de relleno alveolar. Persiste atelectasias subsegmentarias en lóbulo inferior izquierdo. Nódulos calcificados en pulmón derecho, el mayor de ellos mide 6 mm en segmento lateral del LM. Grandes vasos mediastínicos de trayecto normal. Tronco de arteria pulmonar mide 32 mm. No se observa derrame pleural ni neumotorax. No se observa linfonodos mediastínicos aumentados de tamaño. Corazón de tamaño normal. Placas de ateroma calcificadas en arco aórtico

Impresión:
Regresión parcial de neumonía basal derecha. Pequeños focos de vidrio esmerilado peribronquial de aspecto inflamatorio en lóbulos superiores. Signos de bronquiolitis constrictiva. Aumento de calibre tronco arteria pulmonar. Ateromatosis aórtica.